Tomografía computada de tórax

Hallazgos:
Vía aérea principal permeable. No se observa focos de condensación ni nódulos pulmonares sospechosos. Bandas atelectásicas bibasales. No se observa derrame pleural. Grandes vasos mediastínicos permeables y de calibre normal. Placas de ateroma parcialmente calcificadas aórticas y troncos supraaórticos. Corazón de tamaño normal. Extensas calcificaciones en arterias coronarias. No se observa derrame pericárdico. Imagen lineal hipodensa subendocardica septoapical en el VI. No se identifica adenopatías. Esqueleto torácico sin lesiones destructivas. Tornillo en cabeza humeral derecha.

Impresión diagnóstica:
Ateromatosis aortocoronaria. Secuela isquémica apical en VI.